Informe de TC de tórax
Descripción de hallazgos: Árbol traqueobronquial principal permeable. No se observa foco de condensación. Han aparecido múltiples nódulos sólidos bilaterales (al menos 10), de distribución aleatoria, de hasta 6 mm. A modo ejemplo en el segmento posterior (imagen 100) y anterior del lóbulo superior derecho (imagen 122), en el segmento superior del lóbulo inferior izquierdo (imagen 132), en el segmento basal posterior del lóbulo inferior izquierdo (imagen 188), entre otros. Diminución de tamaño de los dos nódulos sólidos pulmonares izquierdos visibles en examen previo, el ubicado en el segmento apicoposterior del lóbulo superior izquierdo mide 4 mm (imagen 119) y el ubicado a en el segmento basal anteromedial del lóbulo inferior izquierdo actualmente mide 5 mm (imagen 185). Leve enfisema paraseptal y trazas de enfisema centrolobulillar. No se observa derrame pleural ni pericárdico. Corazón tamaño normal. Grandes vasos mediastínicos de calibre conservado. Ateromatosis aórtica, de vasos supraaórticos y coronarias. Reservorio de quimioterapia en región supraclavicular izquierda con extremo distal de catéter en vena cava superior. Adenopatías subaórtica de 10 mm, subcarinal de 13 mm, hiliares derechas de hasta 9 mm y epipericárdica las derechas de hasta 10 mm. No han aparecido lesiones óseas de aspecto agresivo.
Impresión diagnóstica: Progresión en el número de los nódulos pulmonares bilaterales, compatibles con metástasis. Diminución de tamaño de los dos nódulos visualizados en estudio previo. Adenopatías hiliares y mediastínicas de aspecto secundario. Resto sin cambios significativos consignar.